TOMOGRAFÍA COMPUTADA DE TÓRAX

DESCRIPCIÓN DE HALLAZGOS:
Árbol traqueobronquial principal permeable. No se identifiquen imágenes de condensación ni nódulos pulmonares sospechosos. En particular la opacidad nodular proyectada a la región apical izquierda en radiografía, se corresponde con sobre proyección de estructuras óseas normales de la pared torácica. Pequeño opacidad nodular de 3 mm y de morfología poligonal en lóbulo superior derecho, que puede corresponder a un linfonodo intrapulmonar. Grandes vasos mediastínicos de calibre y trayecto conservado. Superficies pleurales y pericardio sin alteraciones. Corazón de tamaño normal. No se identifican adenopatías mediastínicas. Esqueleto torácico sin lesiones agresivas.

IMPRESIÓN DIAGNÓSTICA:
Examen sin hallazgos patológicos significativos.